Descripción de hallazgos:
Árbol tráqueo bronquial de calibre y disposición habitual. Vasos supraaórticos de configuración normal. Aorta de configuración y calibre normal. Arteria pulmonar con un diámetro dentro de límites normales a nivel de su tronco principal. Se identifica a nivel paratraqueal inferior una imagen compatible con adenopatía calcificada de hasta 9 mm. Corazón de tamaño normal. Pulmones hiperinsuflados, presentan enfisema global avanzado. Nódulo de 9 mm en el segmento apicoposterior del lobulo superior izquierdo , de contorno irregular y con pequeñas calcificaciones periféricas. Nódulo de 10 mm aproximadamente en el segmento apical del lobulo superior derecho, de contorno irregular. . No observo derrame pleural. No observo signos de neumotórax.

Impresión:
Severo enfisema pulmonar. Opacidades en ambos vértices pulmonares que probablemente correspondan a procesos cicatriciales. No es posible descartar la posibilidad de lesión neoplásica.